Informe de TC de tórax
Hallazgos: Tráquea y bronquios de calibre normal, permeables. Nódulo subpleural de 2 mm en segmento lateral del lóbulo medio (imagen 184). No se identifica áreas de condensación. Espacios pleurales sin evidencias de derrame. Corazón de tamaño normal. Arteria pulmonar de calibre normal. Aorta de calibre y trayecto normales. No se identifica adenopatías mediastínicas. Aumento de densidad de las partes blandas de la región cervical anterior e inferior, posiblemente en contexto postquirúrgico. No se identifica lesiones óseas infiltrativas.
Impresión: Pequeño nódulo pulmonar del lóbulo medio, de naturaleza indeterminada.